Tomografía computada de tórax
Hallazgos: Artefacto por movimiento respiratorio. Árbol tráqueo-bronquial principal permeable. Calcificaciones parietales en bronquios segmentarios. Condensación prácticamente completa del lóbulo inferior izquierdo. Focos de condensación en el lóbulo medio, en la periferia del segmento basal lateral del lóbulo inferior derecho y en localización subpleural del segmento ápicoposterior del lóbulo superior izquierdo, con un nòdulo mixto de 6 mm adyacente. No observo opacidades nodulares en vidrio esmerilado ni condensaciones con halo reverso. Superficies pleurales y pericardio sin alteraciones. No se observa derrame pleural significativo. Corazón de tamaño normal. No se observa derrame pericárdico. El tronco arteria pulmonar mide 31 mm, sin cambios. El resto de los grandes vasos mediastínicos presentan trayecto y calibre normal. Ateromatosis cálcica del arco aórtico, de la arteria innominada y de la subclavia izquierda. Numerosas adenopatías mediastínicas e hiliares bilaterales, de hasta 13 mm, de similar tamaño que en estudio previo.
Impresión diagnóstica: Condensaciones multifocales, de naturaleza indeterminada, que pueden estar en contexto inflamatorio - infeccioso. Los hallazgos son inespecíficos para COVID-19, por tanto se debe considerar otros agentes etiológicos. Controlar. Tronco de la arteria pulmonar aumentado de calibre, sin cambios. Adenopatías mediastínicas e hiliares bilaterales, sin cambios.